Tomografía computada de tórax

Hallazgos:
Tráquea y bronquios principales permeables. Derrame pleural derecho loculado con componente que se ubica en la región superior a la altura y distal al cayado aórtico y otro componente en la cisura mayor y región subdiafragmática. Condensación en los segmentos anterior, posterior y lateral del lóbulo inferior derecho, asociado a disminución de volumen. Mínimo neumotórax marginal derecho. En el hemitórax izquierdo se observa discreto derrame pleural y condensación basal posterior subpleural. Grandes vasos de configuración y calibre conservado. Linfonodos hiliares derechos aumentados de tamaño, más probablemente reactivos. Cambios post quirúrgicos en el ápice del pulmón derecho secundario a resección de bulas. Pequeño foco en vidrio esmerilado en el segmento ápico posterior del lóbulo superior izquierdo, periférico. Corazón de tamaño normal. Vía venosa con extremo insinuado en aurícula.

Impresión diagnóstica:
Condensación del lóbulo inferior derecho. Derrame pleural derecho loculado. Mínimo neumotórax derecho. Linfonodos hiliares derechos aumentados de tamaño, más probablemente reactivos.